Informe de TC de tórax
Descripción de hallazgos: Tráquea y bronquios permeables, de calibre conservado. Leves cambios fibrosos en el lóbulo superior izquierdo. No se observan focos de condensación ni nódulos pulmonares sospechosos. No se observa derrame pleural. Grandes vasos de trayecto y calibre conservado. Defecto de llene en la vena yugular interna izquierda sospechoso de un trombo a este nivel. No se observan signos de tromboembolismo pulmonar. Ateroesclerosis aórtica y de arterias coronarias. Corazón de tamaño normal. Pericardio sin alteraciones. Linfonodos hiliares y mediastínicos normales. Cambios post quirúrgicos mamarios izquierdos.
Impresión: Sin evidencias de diseminación secundaria en el tórax. Cambios cicatriciales secundarios a neumonitis actínica en el lóbulo superior izquierdo. Mastectomía izquierda. Trombosis parcial de la vena yugular interna izquierda.